TC DE TÓRAX
HALLAZGOS: Árbol tráqueo-bronquial principal permeable. Grandes vasos mediastínicos de trayecto y calibre normal. Pulmones bien insuflados, sin imágenes de condensación ni nódulos. No se observa derrame pleural. No se observa linfonodos mediastínicos aumentados de tamaño. Corazón de tamaño normal.
IMPRESIÓN DIAGNÓSTICA: Control de sarcoma operado, sin evidencia de compromiso torácico secundario.